Tomografía computada de tórax
Hallazgos: Grandes vasos mediastínicos de calibre y trayecto normales. Foco de condensacion con componente atelectásico en el LII, con extensas areas hipodensas en su espesor, lo que no ha variado significativamente. El bronquio lobar inferior izquierdo, la arteria interlobar y la vena pulmonar inferior izquierda se observan amputadas. Ha aumentado el derrame pleural izquierdo, con signos de loculación. No han aparecido otros focos de condensación. Corazón de tamaño normal, sin signos de sobrecarga de ventriculo derecho. Adenopatias subcarinales hipodensas de aproximadamente 13 mm. Adenopatia hiliar izquierde de 8 mm, adyacente a la vena pulmonar superior. Leve derrame pericárdico Placas calcificadas en arteria subclavia derecha Esqueleto torácico sin lesiones traumáticas ni destructivas.
Impresión diagnóstica: Condensación y atelectasia del LII, de aspecto neoplásico. Adenopatia subcarinal e hiliar izquierda Leve aumento del derrame pleural izquierdo, parcialmente loculado. Leve derrame pericárdico